Informe de TC de tórax
Antecedentes clínicos : lupus eritematoso sistémico. Tratamiento: azatioprina. y corticoides. Hallazgos Traquea y bronquios principales permeables Bronquiectasias cilíndricas leves en el lóbulo medio y língula língula, estas últimas asociadas a densidades reticulares de aspecto residual. No se observan focos de condensación ni nódulos sospechosos. Septos interlobulillares engrosados de contorno liso en ambas bases pulmonares con algunas pequeñas áreas de tenue opacidad en vidrio esmerilado parcheadas, estas últimas muestran leve predominio peri bronquial y que persisten en adquisición en decúbito prono. Grandes vasos mediastínicos de calibre y trayecto normales. Placas de ateroma calcificadas en arco de la aorta Corazón de tamaño normal. Calcificaciones en vasos coronarios. Pericardio normal. No se observa derrame pleural ni pericárdico. No se observan adenopatías mediastínicas. Cambios degenerativos de columna dorsal, con moderada osteopenia y acuñamiento de dos cuerpos vertebrales. Escaso remanente timico en mediastino anterior. Pequeña hernia hiatal.
Impresión diagnóstica: Los septos interlobulillares engrosados y las opacidades en vidrio esmerilado pueden estar en el contexto de cuadro inflamatorio. Ateromatosis aorto coronaria. Osteopenia y aplastamiento de dos cuerpos vertebrales dorsales. Se sugiere controlar.